Descripción de hallazgos:
Examen técnicamente adecuado, con buena opacificación de la arteria pulmonar y sus ramas. Se han resuelto los defectos de llene visualizados previamente en las ramas pulmonares para el lóbulo medio y subsegmentarias basales posteriores derechas. No se identifican defectos de llenado de reciente aparición. Cámaras cardíacas de tamaño conservado, con relación VD/VI <1. No se observa derrame pericárdico. Calcificaciones coronarias. El tronco de la arteria pulmonar mide 28 mm de diámetro. Ateromatosis calcificada de vasos supraaórticos y aorta. Adenopatías hiliares bilaterales de hasta 11 mm, sin variaciones. Tráquea y bronquios principales permeables. Se han resuelto los extensos focos de condensación bilaterales, actualmente han sido reemplazados por tenues opacidades lineales y en vidrio esmerilado periféricas. Enfisema pulmonar paraseptal biapical leve, mayor a derecha. No se observa derrame pleural ni nódulos de carácter sospechoso. Hernia diafragmática posterior izquierda de contenido adiposo, no complicada, sin cambios. Estructura ósea sin lesiones de aspecto agresivo. Cambios degenerativos de la columna dorsolumbar, con acuñamiento anterior de los cuerpos vertebrales T11 y T12, sin variaciones.

Impresión:
Sin signos de tromboembolismo pulmonar agudo ni crónico. Opacidades pulmonares periféricas escasas, concordantes con evolución tardía de cuadro infeccioso conocido. Enfisema pulmonar. Adenopatías hiliares bilaterales, sin cambios. Ateromatosis aortocoronaria.